Hallazgos:
Árbol tráqueo-bronquial principal permeable. Engrosamiento de las paredes bronquiales y bronquiolares. Grandes vasos mediastínicos de trayecto y calibre normal, con placas calcicas parietales en arco aortico y vasos supra aorticos. Enfisema paraseptal centrolobulillar de predominio en bi apical y en lobulo superior derecho. En parénquima pulmonar se identifican múltiples pequeños nódulos centrolobulillares en las regiones medias y superiores. Nódulo de 4 mm en segmento posterior del lobulo superior derecho. Nódulo de 4 mm en segmento superior del lobulo inferior derecho. No se observa derrame pleural. No se observa linfonodos mediastínicos aumentados de tamaño. Corazón de tamaño normal. Ateromatosis calcica de arterias coronarias. Fracturas costales posteriores izquierdas consolidadas. Hernia hiatal por deslizamiento.

Impresión:
Enfisema pulmonar. Signos de bronquiolitis respiratoria-enfermedad pulmonar intersticial asociada al tabaco. Pequeños nódulos pulmonares derechos, de naturaleza indeterminada. Ateromatosis calcica aortica, de vasos supra aorticos y arterias coronarias.